Tomografía computada de tórax

Antecedentes clínicos:
Búsqueda de foco infeccioso.

Descripción de hallazgos:
Tubo traqueal bien situado. Vía aérea permeable. Focos de condensación en el lóbulo superior y los lóbulos inferiores asociado a opacidades en vidrio esmerilado periféricas y peribroncovasculares más destacadas en el lóbulo superior izquierdo. No se observa engrosamiento intersticial que sugiera edema. Leve derrame pleural bilateral, sin signos de loculación. Aorta de trayecto y calibre conservado. Arteria pulmonar levemente aumentada de calibre, mide 32 mm. En el territorio vascular pulmonar no se observan signos de tromboembolismo. Corazón aumentado de tamaño a expensas de las cavidades derechas. No se observan trombos intracavitarios. Vías venosas en vena cava superior. Linfonodos hiliares y mediastínicos de tamaño normal. Esófago de grosor conservado. Estructura ósea sin lesiones.

Impresión:
Focos de condensación y vidrio esmerilado bilaterales, posiblemente un compromiso infeccioso. Leve derrame pleural bilateral. Cardiomegalia dependiente de las cavidades derechas. Aumento de calibre de la arteria pulmonar